TOMOGRAFÍA COMPUTADA DE TÓRAX

HALLAZGOS:
No se observa neumomediastino ni neumotórax. Leve aumento de volumen y densidad de las partes blandas por sobre la escotadura esternal, concordante con procedimiento reciente. No se observa signos de sangrado activo ni colecciones mediastínicas Leve derrame pleural bilateral, mayor a derecha y de discreta mayor cuantía que en examen previo. No se observa trombos en las ramas principales de la arteria pulmonar. Resto sin variaciones significativas.